Hallazgos: Se logra adecuado contraste a nivel de arteria pulmonar y ramas segmentarias. Se observan defectos de llene compatibles con trombos en extremo distal de arteria pulmonar derecha, con extensión a ramas segmentarias de ambos lóbulos. A izquierda se observa compromiso de rama del lóbulo inferior y segmentarias. Arteria pulmonar a nivel de la bifurcación de calibre normal, mide 20 mm. Cámaras cardiacas de tamaño normal, sin desviación de septo y con relación VD/VI menor a 1. Árbol tráqueo-bronquial principal permeable. Pulmones bien insuflados, sin imágenes de condensación ni patrón en mosaico. Aorta de calibre normal. No se observa derrame pleural. No se observa linfonodos mediastínicos aumentados de tamaño. Estructura ósea sin alteraciones significativa.
Impresión: Tromboembolismo pulmonar, con compromiso lobar y segmentario, sin signos de sobrecarga derecha.